Informe de TC de tórax

Hallazgos:
Examen técnicamente adecuado, con buena opacificación de la arteria pulmonar y sus ramas. No se observan defectos de llene endovasculares en el árbol arterial pulmonar compatibles con trombos. Tronco de la arteria pulmonar de 24 mm de diámetro. Relación VD/VI < 1. Ambos valores en rango normal. Restantes vasos mediastínicos sin alteraciones. Corazón de tamaño normal. No se observa derrame pericárdico. No se observan linfonodos mediastínicos aumentados de tamaño. Árbol traqueo-bronquial principal permeable. Parénquima pulmonar sin imágenes de condensación ni nódulos sospechosos. Tenues densidades micronodulares centrolobulillares y en vidrio esmerilado periféricas, inespecíficas. No se observa derrame pleural. Esqueleto torácico sin lesiones destructivas. Cambios degenerativos multisegmentarios de la columna dorsal. Hernias diafragmáticas posteriores con contenido adiposo.

Impresión:
Examen sin evidencia de tromboembolismo pulmonar.